Descripción de hallazgos:
Arbol tráqueo bronquial principal permeable. Densidades lineales y en viddrio esmerilado en el segmento apicoposterior del lóbulo superior izquierdo, compatibles con cambios postactínicos. Pequeños nodulos pulmonares calcificados de aspecto residual en ambos lóbulos superiores. Superficies pleurales y pericardio sin alteraciones. Corazón de tamaño normal. Grandes vasos mediastínicos de trayecto conservado. El tronco de la arteria pulmonar mide 28 mm., la aorta descendente mide 26 mm y la aorta ascendente presenta un diámetro de 45 mm. No se observa linfonodos mediastínicos aumentados de tamaño. En el esqueleto torácico se observan varias lesiones osteolíticas con destrucción de las corticales óseas principalmente a nivel de la décima costilla derecha, arco anterior de la septima costilla izquierda (con fractura asociada) y varias vertebras dorsales, la mayor a nivel de D11, con protrusión hacia el canal.

Impresión:
Lesiones óseas osteolíticas sugerentes de metástasis. Enfisema paraseptal izquierdo leve. Secuelas de neumontis actinica en LSI Dilatación aneurismática de la aorta ascendente.